Tomografía computada de tórax
Hallazgos: Tráquea y bronquios principales permeables. No observo masas ni nódulos pulmonares sospechosos. Areas de atrapamiento aéreo en el lóbulo medio y pequeñas atelectasias en los lóbulos inferiores. No hay derrame pleural ni pericárdico. Ganglio de 2.8 cm. en ubicación paratraqueal inferior derecha, con pérdida del hilio adiposo, otro linfonodo adyacente, de 8 mm. de similares características. No observo adenopatías infraclaviculares ni axilares. Aorta torácica de calibre normal con moderada ateromatosis mixta del arco y segmento descendente. Corazón de tamaño normal. En arco posterior de la décima costilla izquierda se ve un área de alteración del trabeculado, mal delimitada, sin compromiso significativo de las corticales, de aspecto no agresivo. Fenómenos degenerativos disco - vertebrales dorsales.
Impresión: Voluminosa adenopatía mediastínica. Lesión ósea de arco costal posterior bajo a izquierda, inespecífica. Ateromatosis de la aorta torácica.